Informe de TC de tórax
Hallazgos: Árbol traqueo-bronquial principal permeable. Bronquiectasia cilíndrica del segmento basal posterior del lóbulo inferior derecho. Densidades lineales de aspecto residual en el segmento posterior del lóbulo superior derecho y segmentos basales de los lóbulos inferiores. Superficies pleurales y pericardio sin alteraciones. Disminución de calibre de la vena yugular interna izquierda y tronco braquiocefálico izquierdo asociado a circulación colateral secundario a trombosis previa. Esta circulación colateral incluye varices esofágicas en el tercio proximal. Resto de grandes vasos mediastínicos de calibre y trayecto normales. Se observan placas de ateroma calcificadas en arco aórtico. Reservorio de quimioterapia en hemitórax izquierdo con catéter venoso con extremo distal en vena cava superior. Corazón de tamaño normal. Linfonodos mediastínicos de morfología y tamaño conservados. Cambios postquirúrgicos en esófago distal con esófago-entero anastomosis.
Impresión: Trombosis de aspecto crónica de vena yugular y troncobraquicefálico izquierdo, con colaterales que incluyen varices esofágicas proximales. Densidades lineales de aspecto residual en lóbulo superior derecho y lóbulos inferiores. Ateromatosis aórtica.